TC de tórax
Descripción de hallazgos: Pulmones hipoinsuflados. Artefacto de movimiento respiratorio. Vía aérea principal permeable. Algunas opacidades en vidrio esmerilado bilaterales, ubicadas en la región apical derecha, en el lóbulo superior izquierdo y en los lóbulos inferiores, la mayoría de distribución periférica. No se identifican nódulos sospechosos. Nódulo intracisural derecho de 4 mm (imagen 201), compatible con linfonodo. No se observa derrame pleural. Corazón de tamaño normal, sin derrame pericárdico. Ateromatosis coronaria. Grandes vasos mediastínicos de calibre normal. Ateromatosis aórtica y de vasos supraaórticos. No se observan linfonodos aumentados de tamaño. Esqueleto torácico sin lesiones traumáticas ni destructivas. Nódulo suprarrenal izquierdo de 45 mm de diámetro y 12 UH.
Impresión: Opacidades en vidrio esmerilado bilaterales, con patrón probable de COVID-19. Ateromatosis aortocoronaria y de vasos supraaórticos. Nódulo suprarrenal izquierdo, indeterminado.